Informe de TC de tórax
Hallazgos: Nódulo de 3.5 mm de diámetro en el segmento apico posterior del lóbulo superior izquierdo. Fin imagen lineal periférica y engrosamiento subpleural en el lóbulo inferior derecho de aspecto inespecífico. El árbol traqueo bronquial principal se observa permeable. No se observa linfonodos mediastínicos aumentados de tamaño. Estructuras vasculares mediastínicas sin alteraciones. No se observa lesiones en el esqueleto visible.
Impresión: Pequeño nódulo de naturaleza indeterminada en el lóbulo superior izquierdo.